Hallazgos: Se logra adecuado contraste a nivel de arteria pulmonar y sus ramas segmentarias. No se identifica defectos de llene endoluminales sugerentes de trombos. Arteria pulmonar de calibre normal, mide 18 mm. La relación ventrículo derecho - ventrículo izquierdo es mayor a 1. No se observa desviación del tabique interventricular hacia la izquierda. Raíz aórtica plano valvular 2,5 cm, plano sinusal 3,7 cm unión sinotubular 3,0 cm. Aorta ascendente 4,7 cm Arco aórtico proximal 3,6 cm Arco aórtico distal 3,7 cm Istmo 2,6 cm. Aorta descendente proximal 2,0 cm. Aorta descendente tercio medio 2,0 cm Aorta descendente supradiafragmática 1,9 cm. Pequeñas placas de ateroma calcificadas en aorta descendente. Calcificaciones en velos aórticos. Corazón de tamaño normal, sin derrame pericárdico. Árbol tráqueo-bronquial principal de calibre normal y permeable. Pulmones adecuadamente insuflados. Múltiples nódulos calcificados bilaterales, menores de 3mm. Pequeña opacidad periferica en vidrio esmerilado , de 4mm, en el segmento lateral del LMD, inespecifica. No se observa nódulos pulmonares solidos mayores de 3 mm. No hay derrame pleural ni neumotórax. No se observa linfonodos mediastínicos mayores a 10 mm.
Impresión diagnóstica: Aneurisma de aorta ascendente. Nodulo con atenuación en vidrio esmerilado en el lóbulo medio. Se sugiere controlar.